Hallazgos:
Tubo traqueal en posición baja, a 8 mm de la carina- Tráquea y bronquios principales permeables. Opacidades centrolobulillares en vidrio esmerilado en ambos lóbulos superiores, mayor a derecha. Grueso foco de condensación en el lóbulo inferior derecho, y otro de menor tamaño en la periferia del LII. Atelectasia subsegmentaria en el lóbulo inferior izquierdo. Derrame pleural laminar bilateral. Catéter subclavio derecho con extremo en vena cava superior. Corazón de tamaño normal. Moderado derrame pericárdico. Grandes vasos mediastínicos de calibre conservado, permeables. El tronco de la arteria pulmonar mide 23 mm. No se identifican linfonodos mediastínicos aumentados de tamaño. Sonda enteral (2) con extremo infradiafragmático. No se visualiza lesiones óseas destructivas.

Impresión diagnóstica:
Focos de condensación en lóbulos inferiores, mayor a derecha, asociado a opacidades en vidrio esmerilado en ambos lóbulos superiores de aspecto inflamatorio-infeccioso. Moderado derrame pericárdico. Derrame pleural derecho laminar.